Informe de TC de tórax
Hallazgos: Árbol traqueo-bronquial principal permeable. Pulmones adecuadamente insuflados, sin imágenes de condensación. Nódulos de 2 mm en el segmento anterior del LSI (imagen 101) y en el segmento posterior del LII (imagen 228), sin cambios. Nódulo endobronquial el segmento anterior del lóbulo superior izquierdo de en 5 mm, también sin cambios. No han aparecido nuevas imágenes nodulares. Superficies pleurales y pericardio sin alteraciones. Corazón de tamaño normal. Grandes vasos mediastínicos de trayecto y calibre normales. No se observa linfonodos mediastínicos aumentados de tamaño. Esqueleto torácico sin lesiones.
Impresión: Pequeños nódulos pulmonares izquierdos, sin cambios.